Tomografía computada de tórax
Hallazgos: Artefactos de movimiento y de endurecimiento del haz que dificultan la interpretación de las imágenes. Cambios postquirúrgicos de artrodesis de la columna dorsal con tornillos transpediculares y barras de fijación posterior. El extremo distal del tornillo derecho en el segmento para el cuerpo vertebral de D8 se ubica en el mediastino posterior, contactando e improntando levemente la porción posterolateral derecha de la aorta descendente, sin signos de extravasación de medio de contraste evidentes. El extremo distal del tornillo derecho en el segmento para el cuerpo vertebral de D9 se ubica en el mediastino posterior a menos de 1 mm de distancia de la pared posterolateral de la aorta descendente, con un discreto plano de clivaje, sin signos de extravasación de contraste. No se evidencia compromiso de arterias intercostales posteriores a estos niveles. El resto de la aorta torácica presenta calibre y trayecto conservados en todos sus segmentos. Árbol traqueobronquial principal permeable. No se observan imágenes de condensación ni nódulos mayores de 4 mm. Atelectasias subsegmentarias basales izquierdas. Pericardio sin alteraciones. Corazón de tamaño normal. Tronco de la arteria pulmonar de 28 mm de diámetro. Linfonodos mediastínicos de tamaño normal. Esqueleto torácico sin lesiones destructivas. Enfisema de partes las blandas de la región dorsal baja y tubos de drenaje en el celular subcutáneo con extremos distales a nivel de la región cervical. Catéter venoso central yugular derecho con extremo distal en vena cava superior.
Impresión: Cambios post quirúrgicos de artrodesis de columna dorsal, con tornillos transpediculares de los segmentos D8 y D9 que contactan la pared posterolateral de la aorta torácica, sin evidencias de lesión aórtica ni de arterias intercostales posteriores.